Tomografía computada de tórax
Hallazgos: Al comparar con estudio previo del 04 de noviembre han aumentado significativamente en número y tamaño las lesiones pulmonares visibles. El nódulo que medía 5 mm, actualmente mide 8,4 cm. Hay una lesión pulmonar grande en el lóbulo inferior extendiéndose hacia la región hiliar que invade la pared de la aurícula izquierda y la vena pulmonar inferior. Esta lesión mide 6,7 cm aproximadamente. En el segmento medial del lóbulo inferior se observa también una lesión grande de 5,7 cm de diámetro. Algunas de las lesiones visibles contactan con la superficie pleural mediastínica, una de ellas se ubica en el lóbulo medio, mide 4,2 cm e invade el tejido adiposo mediastínico adyacente al pericardio. En el pulmón izquierdo se observan numerosos nódulos, los mayores de los cuales se ubican en situación central y miden 3,2 y 2,4 cm de diámetro, respectivamente. En el lóbulo inferior derecho se observan áreas de ocupación del espacio aéreo y engrosamiento septal, también con aspecto de compromiso secundario. Grandes vasos de configuración y calibre conservado. Corazón de tamaño normal. No se observa derrame pericárdico.
Impresión: Osteosarcoma metastásico con evidencias de progresión del compromiso pulmonar y extensión hacia el mediastino de uno de los nódulos, con invasión de la vena pulmonar inferior derecha y en la aurícula izquierda. /addendum 3/8/2011 Addendum escrito por: e enero del año 2011: El nódulo del segmento posterior del LSD media 5,7 cm. y actualmente mide 8,4 cm. Los nódulos de 4,2 y 3,1 cm. ubicados en el segmento basal medial del LID actualmente miden 5,9 y 4,6 cm. respectivamente. Un nódulo del segmento medial del LM media 2,5 cm. y actualmente alcanza 4,3 cm. Un nódulo del segmento lingular inferior media 1,4 y actualmente mide 2,6 cm. El resto de los Nódulos en su mayoría han aumentado de tamaño.